Tomografía computada de tórax
Descripción de hallazgos: Árbol traqueobronquial principal permeable. Grandes vasos mediastínicos de calibre y trayecto conservados. Aislado enfisema centrilobulillar bilateral de predominio en los lóbulos superiores. No se observan condensaciones ni derrame pleural. No se visualizan adenopatías mediastínicas. Corazón de tamaño normal. No se aprecian lesiones óseas toráxicas traumáticas o destructivas.
Impresión diagnóstica: Examen sin hallazgos de diseminación toráxica de patología de base. Mínimo enfisema pulmonar.